TC de tórax

Antecedentes:
Obs lesión isquémica de la pared posterior de la tráquea. Obs perforación traqueal. Obs neumonía. Meningococemia. VM prolongada. Se cuenta con examen previo del 11-6-19 para comparar.

Hallazgos:
Vía aérea principal permeable. Se visualizan cánula traqueal por traqueostomía a 48 mm de la carina. Secreciones en lumen traqueal. No se observa signos de una perforación traqueal. Las atelectasias de los lóbulos inferiores han disminuido respecto a estudio previo. No se observa imágenes de condensación. Nódulo pulmonar sólido de 6 mm en el segmento superior del lóbulo inferior izquierdo (imagen 136). No se observan otros nódulos pulmonares mayores 5 mm diámetro. El derrame pleural bilateral ha disminuido respecto a examen previo , sin signos de organización, siendo actualmente leve a derecha. No se observa neumotórax. Pericardio fino. Corazón con dilatación de cavidades a izquierda. Grandes vasos mediastínicos de calibre y trayecto conservados. Tronco de la arteria pulmonar de 28 mm. Catéter venoso periférico derecho con extremo distal en vena cava superior. Vía venosa central yugular derecha con extremo en vena cava superior. Catéter de hemodiálisis yugular derecho con extremo en unión cavo atrial. No se observan linfonodos mediastínicos aumentados de tamaño. Espondilosis dorsal. No se observan lesiones óseas traumáticas ni destructivas en esqueleto torácico. Pequeñas imágenes hipodensas tiroideas bilaterales, similar a estudio previo. Sonda enteral con extremo distal infradiafragmático.